INFORME DE TC DE TÓRAX

ANTECEDENTES:
Examen preoperatorio.

DESCRIPCIÓN DE HALLAZGOS:
Vía aérea permeable. Engrosamiento paredes bronquiales y secreciones bronquiales en los lóbulos inferiores. Bandas atelectásicas subsegmentarias posteriores. No se observan focos de condensación o nódulos mayores de 5 mm. Superficies pleurales normales. Aorta torácica trayecto y calibre normal. Calcificaciones parietales en el cayado y aorta descendente. En la aorta ascendente no se observan placas de calcio. Arteria pulmonar de calibre conservado. Extensas calcificaciones coronarias. Corazón de tamaño normal. La mínima distancia de la pared del VD al esternón es de 15 mm. Leve derrame pericárdico. Linfonodos hiliares y mediastínicos normales. Estructura ósea sin lesiones. Vía venosa en tronco venoso braquiocefálico izquierdo.

IMPRESIÓN:
Signos inflamatorios bronquiales. Aterosclerosis aórtica y coronaria.